Tomografía computada de tórax

Hallazgos:
Árbol tráqueo-bronquial principal permeable. Grandes vasos mediastínicos de trayecto y calibre normal. Pulmones bien insuflados. Condensación periférica de base pleural del segmento posterior basal izquierdo. Nódulo de 2 mm en segmento basal posterior del lóbulo inferior derecho. Nódulo de 2 mm en segmento apical del LSD. No se observa derrame pleural. No se observa linfonodos mediastínicos aumentados de tamaño. Pequeño linfonodos hiliar derecho y mediastínico calcificados. Corazón de tamaño aumentado por aumento de cavidades izquierdas.

Impresión diagnóstica:
Condensación periférica del segmento posterior basal izquierdo. Nódulos pulmonares de naturaleza indeterminada. Cardiomegalia.